TOMOGRAFÍA COMPUTADA DE TÓRAX

HALLAZGOS:
Árbol traqueo-bronquial principal permeable. No se identifican imágenes de condensación ni nódulos sospechosos. Opacidad nodular poligonal en língula (imagen 182) de 3 mm, con aspecto de un linfonodo intrapulmonar. Superficies pleurales y pericardio sin alteraciones. Corazón de tamaño normal. Grandes vasos mediastínicos de calibre y trayecto normales. Como variante la arteria vertebral izquierda nace del arco aórtico. Algunas placas ateromatosas aórticas hipodensas parcialmente calcificadas en el arco y segmento descendente. No se identifican adenopatías mediastínicas. Esqueleto torácico sin lesiones destructivas evidentes.

IMPRESIÓN DIAGNÓSTICA:
Ateromatosis aórtica leve.